INFORME DE TC DE TÓRAX

DESCRIPCIÓN DE HALLAZGOS:
Árbol traqueo-bronquial principal permeable. No se identifican imágenes de condensación. En el presente estudio han aparecido numerosos nódulos pulmonares sólidos bilaterales (al menos 12) de distribución al azar, con uno de mayor tamaño de 12 mm en el segmento anterior del lóbulo superior derecho y otro de 10 mm en el segmento basal posterior del lóbulo inferior izquierdo. Los tres nódulos derechos adyacentes entre sí y descritos en estudio previo, actualmente se observan de menor tamaño, con el mayor de ellos de 5 mm (imagen 168 y que en estudio previo medía 10 mm). Opacidades lineales bibasales, posiblemente atelectásicas. Superficies pleurales y pericardio sin alteraciones. Corazón de tamaño normal. Grandes vasos mediastínicos de calibre y trayecto conservados. No se identifica linfonodos mediastínicos ni axilares aumentados de tamaño. Esqueleto torácico sin lesiones óseas traumáticas ni destructivas evidentes.

IMPRESIÓN:
Han aparecido numerosos nódulos pulmonares bilaterales con el aspecto de implantes secundarios. Los tres nódulos pulmonares descritos en estudio previo, presentan menor tamaño.